Informe de TC de tórax
Hallazgos: Tráquea y bronquios principales permeables. Opacidades en vidrio esmerilado de los segmentos dependientes de los lóbulos inferiores, hipoventilatorias. No se observan focos de condensación pulmonares ni nódulos sospechosos. Cuerpo extraño con densidad metálica en el segmento superior del lóbulo inferior izquierdo, y otro de menor tamaño en el segmento anterior del lóbulo superior izquierdo. Superficies pleurales sin alteraciones. Corazón de tamaño normal. Pericardio fina. Grandes vasos mediastínicos de trayecto y calibre normal. Leve ateromatosis aórtica. No se observan linfonodos mayores de 10 mm. Esqueleto tóracico sin lesiones traumáticas ni destructivas. Colecistolitiasis. Nódulo intramuscular, con densidad adiposa, de oblicuo externo derecho, mide 47 mm, sugiere tumor de estirpe lipomatosa.
Impresión: Ateromatosis aórtica. No se observan procesos expansivos supraclaviculares. Lesión lipomatosa intramuscular del oblicuo externo derecho.